Informe de TC de tórax

Descripción de hallazgos:
Árbol tráqueo-bronquial principal permeable. Grandes vasos mediastínicos de trayecto y calibre normal. Nódulo tiroideo derecho que mide 4 mm. Pulmones bien insuflados, sin imágenes de condensación. Pequeña área de enfisema paraseptal en LSD y centrolobulillar en LII. Nódulo sólido de 5 mm en segmento lateral del lóbulo medio. No se observa derrame pleural. No se observa linfonodos mediastínicos aumentados de tamaño. Corazón de tamaño normal. Espondilosis dorsal.

Impresión diagnóstica:
Nódulo en segmento lateral del lóbulo medio de naturaleza indeterminada.